Antecedentes: Tumor renal izquierdo. Se dispone de tomografía del año 2012 para comparar.
Descripción de hallazgos: Tráquea y bronquios permeables. Bronquiectasia aislada en el lóbulo superior derecho. Nódulo de 4 mm en el lóbulo superior derecho, de contorno bien delimitado y que no estaba presente en tomografía del año 2012 (imagen 60). Otra opacidad nodular es visible en la región apical izquierda de 4 mm (imagen 55). Pequeño nódulo subpleural superior izquierdo adyacente a la cisura de 3 mm (imagen 89). En el hemitórax izquierdo se observan dos pequeños nódulos nódulos no mayores de 4 mm que estaban presentes previamente. Linfonodo en la cisura mayor izquierda. No se observan focos de condensación. Superficies pleurales normales. Aorta torácica y arteria pulmonar de calibre conservado. Placas de ateroma en la pared aórtica y arterias coronarias. Cambios quirúrgicos de revascularización miocárdica. Corazón de tamaño normal. Prótesis valvular aórtica. Calcificaciones en el anillo de la válvula mitral. Linfonodos hiliares y mediastínicos normales. Linfonodos cervicales inferiores y axilares sin alteraciones. Estructura ósea sin lesiones destructivas o infiltrativas.
Impresión: Pequeños nódulos pulmonares apicales que no estaban presentes previamente, inespecíficos. Prótesis valvular aórtica. Aterosclerosis aórtica y coronaria.